Informe de TC de tórax
Hallazgos: Examen técnicamente adecuado, con buena opacificación de la arteria pulmonar y sus ramas. No se identifican defectos de llene compatibles con trombos. El tronco de la arteria pulmonar mide 32 mm. Corazón de tamaño normal , con relación VD/VI <1. No se observa derrame pericárdico. Restantes grandes vasos mediastínicos de trayecto y calibre habituales. Placas de ateroma parcialmente calcificadas en vasos supraaórticos y aorta. Vía venosa con extremo en tronco venoso 10 con izquierdo. Linfonodo hiliar derecho y subcarinales de similar tamaño. Tráquea y bronquios principales permeables. Traqueocele postero lateral derecho no complicado. Algunas secreciones en el tercio medio traqueal. Tapones mucosos en bronquios subsegmentarios basales izquierdos. Opacidades en vidrio esmerilado bilaterales, actualmente de distribución difusa, de mayor extensión y densidad que en estudio previo, que ocupan casi el 80% del espacio aéreo. Se asocian a pequeños focos de relleno alveolar en porciones declives. Han aparecido pequeñas imágenes nodulares en el lóbulo superior derecho y una pequeña condensación condensación en el segmento posterior del lóbulo superior derecho con una imagen aérea en su interior (imagen 99). Enfisema paraseptal sustancial con bulas enfisematosas y en menor proporción enfisema centro acinar. Estructura ósea sin lesiones de aspecto agresivo. Se ha instalado una sonda enteral con extremo distal en el cuerpo gástrico. Pequeña hernia hiatal por deslizamiento.
Impresión: Examen sin evidencias de tromboembolismo pulmonar. Neumonía multifocal de mayor extensión y densidad que en estudio previo. Aparición de pequeños nódulos en el LSD y una condensación cavitada que sugiere una infección intercurrente. Dilatación del tronco de la arteria pulmonar. Enfisema pulmonar. Resto del estudio sin cambios significativos.